TC DE TÓRAX
DESCRIPCIÓN DE HALLAZGOS: Árbol tráqueo-bronquial principal permeable. Leve a moderada dilatación bronquial cilíndrica y varicosa en todos los lóbulos pulmonares, algunos con impactación mucosa y asociadas a focos de condensación en el segmento medial del lóbulo medio y segmento lingular inferior. Foco de condensación triangular de base pleural en el segmento lateral del LID . Area de vidrio esmerilado en el segmento lateral del lóbulo medio. Patron de atenuación en mosaico de perfusión en ambos pulmones- Grandes vasos mediastínicos de trayecto y calibre normal. No se observa derrame pleural. No se observa linfonodos mediastínicos aumentados de tamaño. Corazón de tamaño normal.
IMPRESIÓN: Bronquiectasias bilaterales con signos sugerentes de sobreinfección. Foco neumónico en el lóbulo inferior derecho. El patron de atenuación en mosaico sugiere patología de la vía aérea pequeña (bronquiolitis constrictiva).